Tomografía computada de tórax
Hallazgos: Árbol traqueo bronquial principal permeable. Cambios de aspecto post tratamiento y material de sutura en lóbulo superior derecho y lóbulo medio, sin variaciones. No se observa focos de condensación. Nódulos pulmonares bilaterales de hasta 5 mm, sin cambios significativos en número ni tamaño respecto a estudios anteriores. No se observa derrame pleural. Pericardio sin alteraciones. Corazón de tamaño normal. Grandes vasos mediastínicos de calibre y trayecto normales. No se observa linfonodos mediastínicos aumentados de tamaño. Fractura antigua costales posteriores derechas, sin cambios. Acuñamiento del cuerpo vertebral de L1, sin variaciones. Pequeño nódulo hipodenso tiroideo derecho.
Impresión diagnóstica: Examen sin variaciones significativas.